INFORME DE TC DE TÓRAX
HALLAZGOS: Árbol traqueo-bronquial principal permeable. Enfisema leve paraseptal y centro lobulillar mayor en los lóbulos superiores. Bandas parenquimatosas asociadas a del retracción del parénquima adyacente y bronquiectasias por tracción en el lóbulos superiores de aspecto cicatricial, sin cambios. En el lóbulo superior derecho se asocia a un pequeño foco de condensación periférico Nódulo en vidrio esmerilado en el segmento apical del lóbulo superior derecho de 6 mm, sin variaciones (imagen 54). Ha disminuido de tamaño el nódulo del segmento anterior del lóbulo superior izquierdo, mide 4 mm (imagen 74). Han desaparecido los nódulos de los segmentos basales del lóbulo inferior izquierdo. No han aparecido nuevas lesiones nodulares. No se observa derrame pleural ni derrame pericárdico. Grandes vasos mediastínicos de trayecto conservado. El tronco de la arteria pulmonar mide aproximadamente 26 mm. Corazón de tamaño conservado. No se observan linfonodos mediastínicos aumentados de tamaño. Esqueleto torácico sin lesiones traumáticas ni infiltrativas evidentes Incidentalmente se observa nódulo hipodenso tiroideo derecho de 19 mm. y nódulo mamario ipsilateral de 11 mm.
IMPRESIÓN DIAGNÓSTICA: Enfisema pulmonar y lesiones cicatriciales de lóbulos superiores, sin cambios. Se han resuelto nódulos en lóbulo inferior izquierdo, ha disminuido de tamaño un nódulo del lóbulo superior izquierdo y permanece sin variación un nódulo sub sólido indeterminado del lóbulo superior derecho.